TOMOGRAFÍA COMPUTADA DE TÓRAX
DESCRIPCIÓN DE HALLAZGOS: Examen técnicamente adecuado, con buena opacificación de la arteria pulmonar y sus ramas. No se observan defectos de llene en el árbol arterial pulmonar compatibles con trombos. Tronco de la arteria pulmonar de 28 mm de diámetro. Cámaras cardiacas de tamaño conservado, con relación VD/VI < 1. Aorta de calibre normal. Adenopatías subcarinales e hiliares bilaterales de hasta 16 mm en el hilio izquierdo. Superficies pleurales y pericardio sin alteraciones. Árbol traqueo-bronquial principal permeable. Extensas opacidades en vidrio esmerilado con engrosamiento septal en patrón en empedrado, de distribución peribroncovascular y periférica, asociadas a pequeños focos condensantes periféricos, mayores a derecha. Bandas parenquimatosas hacia porciones declives de ambos lóbulos inferiores. Esqueleto torácico sin lesiones traumáticas ni infiltrativas evidentes. Hemangioma vertebral dorsal medio. Disminución difusa de la densidad hepática, compatible con esteatosis.
IMPRESIÓN: Examen sin evidencias de tromboembolismo pulmonar. Hallazgos tomográficos altamente sugerentes de neumonía por COVID-19. Adenopatías mediastínicas e hiliares. Esteatosis hepática.